HALLAZGOS:
Tráquea y bronquios permeables. Cambios cicatriciales de los lóbulos superiores en las regiones apicales. Enfisema pulmonar de predominio centro lobulillar, mayor en los lóbulos superiores. Han regresado las opacidades de relleno alveolar y en vidrio esmerilado basal bilateral visibles en estudio previo. No se observa derrame pleural. Corazón y grandes vasos sin cambios. Linfonodos hiliares y mediastínicos normales. Pequeña hernia hiatal por deslizamiento.

IMPRESIÓN:
Enfisema pulmonar. Regresión de los focos de vidrio esmerilado y relleno alveolar basal al comparar con estudio previo.